TC de tórax
Hallazgos: Tráquea y bronquios principales permeables. El tubo endotraqueal presenta su extremo distal en situación baja, a la altura de la carina e insinuándose en el bronquio fuente derecho. Múltiples focos de condensación predominantes en segmentos apical y posterior del lóbulo superior derecho y segmento apicoposterior del lóbulo superior izquierdo, asociados a imágenes en vidrio esmerilado distribuidas en forma difusa, de mayor representación en ambos lóbulos superiores. Condensaciones atelectásicas que comprometen casi la totalidad del lóbulo inferior derecho y segmentos basales del lóbulo inferior izquierdo. Derrame pleural bilateral de caracter leve predominante a derecha, de mayor cuantía que en examen previo. Corazón de tamaño conservado. No se identifica derrame pericárdico. Aorta y ramas principales de calibre conservado, permeables. No se observa linfonodos mediastínicos mayores de 10 mm de diámetro. Catéter venoso central ingresando por vena subclavia izquierda con su extremo distal en vena cava superior. Se identifica sonda nasogástrica en el lumen esofágico.
Impresión diagnóstica: Múltiples focos de condensación asociados a imágenes en vidrio esmerilado difusas de acuerdo a lo descrito, no presentes en examen previo, que pudieran corresponder a proceso infeccioso actual. Atelectasia del lóbulo inferior derecho. Derrame pleural bilateral de caracter leve predominante a derecha, de mayor cuantía que en examen previo..